Tomografía computada de tórax
Hallazgos: Árbol traqueo bronquial principal permeable. Leve engrosamiento bronquial bilateral. Opacidad en vidrio esmerilado en el segmento basal lateral del lóbulo inferior izquierdo. No se observan nódulos mayores a 4 mm. Superficies pleurales normales. Pericardio sin alteraciones. Corazón de tamaño normal. Grandes vasos mediastínicos de calibre y trayecto normal. No se observan linfonodos mediastínicos aumentados de tamaño. Esqueleto torácico sin lesiones óseas traumáticas ni infiltradas evidentes.
Impresión: Opacidad en vidrio esmerilado focal en el lóbulo inferior izquierdo de posible etiología inflamatoria.